Informe de TC de tórax

Hallazgos:
Mixoma auricular izquierdo operado. Valvuloplastía mitrotricuspidea. HALLAZGOS: Corazón en cuatro cámaras, levemente aumentada de tamaño. Anillos protésicos en válvula mitral y tricúspidea. Leve dilatación de la aurícula izquierda, mide 49 x 56 mm. En particular no se identifican masas ni trombos. Electrodos epicárdicos. Pericardio sin alteraciones. Grandes vasos mediastínicos de calibre conservado, permeables, el tronco de la arteria pulmonar mide 23 mm. Se observa linfonodos mediastínicos e hiliares calcificados. Traquea y bronquios principales de calibre conservado. No se observan condensaciones ni nódulos pulmonares. Tenue patrón en mosaico inespecífico. Superficies pleurales lisas. Esqueleto óseo sin lesiones destructivas. Calcificación de la glándula suprarrenal derecha. Se observan alambres de esternotomía continuos e indemnes. Cables de electrodos epicárdicos. Hernia de Bochdalek izquierda con contenido adiposo.

Impresión:
Cardiomegalia. Anillos de valvuloplastía mitral y tricúspidea.